TC de tórax

Descripción de hallazgos:
Árbol traqueo-bronquial principal permeable. No se identifican focos de condensación. Opacidades en banda de aspecto atelectásico bibasales y algunas en vidrio esmerilado posiblemente por hipoinsuflación. Leve derrame pleural derecho. En el segmento apical del lóbulo superior derecho se observa un nódulo sólido de 8 mm (87), que no estaba presente en estudio previo. Superficies pleurales sin alteraciones. Corazón de tamaño normal. Calcificaciones en arterias coronarias y stents. Calcificación en el plano del anillo mitral. Grandes vasos mediastínicos permeables. Algunas calcificaciones parietales del arco aórtico y aorta descendente, la cual presenta un trayecto tortuoso. No se observan adenopatías mediastínicas. Deformidad del tórax secundario a una severa cifoescoliosis, con cambios degenerativos de la columna dorsolumbar. Disminución difusa de la densidad ósea del esqueleto torácico. Imagen esclerótica de 11 mm de bordes bien definidos en el cuerpo vertebral de C7, sin cambios respecto a estudio previo.

Impresión:
Leve derrame pleural derecho. Nódulo pulmonar en lóbulo superior derecho de 8 mm, indeterminado. Ateromatosis aorto-coronaria. Severa cifoescoliosis dorsolumbar.